TC DE TÓRAX
HALLAZGOS: Arco traqueo bronquial principal permeable. Tubo endotraqueal en posición adecuada. Derrame pleural izquierdo de moderada cuantía. Focos de condensación en ambos lóbulos inferiores que posiblemente corresponden a fenómenos atelectásicos. Las estructuras vasculares mediastínicas no presentan alteraciones. Cámaras cardiacas de tamaño normal. No se observa derrame pericarrdico.